Hallazgos:
Se logra adecuado contraste a nivel de arteria pulmonar y ramas segmentarias. No se observan defectos de llene sugerentes de trombos. Tronco arteria pulmonar de calibre normal, mide 25 mm a nivel de la bifurcación. Cámaras cardiacas de tamaño normal, sin desviación de septo y con relación VD/VI menor a 1. Grandes vasos mediastínicos de calibre normal. Leve ateromatosis del arco aórtico. Como variante anatómica se identifica un trayecto lateral de la vena ácigos, determinando un "lóbulo de la ácigos". Árbol tráqueo-bronquial principal permeable. No se observan imágenes de condensación ni nódulos sospechosos. Atelectasia subsegmentarias bibasales. Superficies pleurales y pericardio sin alteraciones. No se observa derrame pleural. Adenopatía hiliar derecha de 12 mm. Engrosamiento parietal del fondo vesicular, sin cambios inflamatorios adyacentes.

Impresión diagnóstica:
Examen negativo para tromboembolismo pulmonar. Examen sin evidencia de neumonía. Adenopatía hiliar derecha, inespecífica. Engrosamiento del fondo vesicular. Se sugiere caracterizar con ecografía.